Informe de TC de tórax

Hallazgos:
Árbol tráqueo-bronquial principal permeable. Engrosamiento bronquial leve. En cortes espirativos no se demuestra colapso patologico de la via aerea central ni atrapamiento aereo significativo. Grandes vasos mediastínicos de trayecto y calibre normal. Pulmones sin imágenes de condensación. Pequeños nódulos paracisurales y de base pleural con aspecto de linfonodos intrapulmonares de hasta 3 mm en LSD y lóbulo medio. Nódulo pulmonar de 2 mm en segmento basal lateral del LID. Enfisema paraseptal leve en LS. No se observa derrame pleural. No se observan linfonodos mediastínicos aumentados de tamaño. Corazón de tamaño normal.

Impresión:
Enfisema pulmonar leve. Engrosamiento bronquial leve, reflejando fenómenos inflamatorios de via aerea, no se demostro colapso de via aerea central o atrapamiento significativos en espiracion. Pequeños nódulos pulmonares de naturaleza indeterminada.